Informe de TC de tórax

Hallazgos:
Árbol tráqueo-bronquial principal permeable. Grandes vasos mediastínicos de trayecto y calibre normal. Pulmones bien insuflados, sin evidencias de enfermedad pulmonar intersticial. No se observa derrame pleural. No se observa linfonodos mediastínicos aumentados de tamaño. Corazón de tamaño normal. Discreta dilatacion del esófago, posiblemente en relación con su enfermedad de base.

Impresión:
Sin evidencias de enfermedad pulmonar intersticial.